TC de tórax

Hallazgos:
Examen técnicamente adecuado, con buena opacificación de la arteria pulmonar y sus ramas. Artefacto de movimiento que dificultan la evaluación de las bases pulmonares. No se observan defectos de llene en el árbol arterial pulmonar compatibles con trombos. Tronco de la arteria pulmonar de 29 mm de diámetro. Cámaras cardiacas de tamaño conservado, con relación VD/VI < 1. Grandes vasos mediastínicos de calibre conservado con algunas placas ateromatosas calcificadas en el arco aórtico y vasos supraaórticos. No se observan linfonodos mediastínicos aumentados de tamaño. Superficies pleurales y pericardio sin alteraciones. Árbol traqueo-bronquial principal permeable. Bandas atelectásicas en el lóbulo superior derecho e inferior izquierdo. No observo imágenes de condensación ni nódulos. Hemangioma vertebral en cuerpo de T7.

Impresión diagnóstica:
Examen sin evidencias para tromboembolismo pulmonar. Ateromatosis aórtica. Bandas atelectásicas en el lóbulo superior derecho e inferior izquierdo. Hemangioma vertebral en el cuerpo de T7.